Informe de TC de tórax
Descripción de hallazgos: Vía aérea principal permeable. No se observan focos de condensación. Retículo subpleural y tenues opacidades en vidrio esmerilado, con discreto predominio en las regiones laterales, posteriores y basal Nódulo sólido de 4 mm en la língula (imagen 145). No se identifica derrame pleural ni pericárdico. Corazón de tamaño normal. Mínima ateromatosis coronaria. Grandes vasos mediastínicos permeables, de calibre normal. El tronco de la arteria pulmonar mide 26 mm. Ateromatosis aórtica y de vasos supraaórticos, la más significativa en el aspecto proximal de la subclavia izquierda, con estenosis no significativa. No se observan linfonodos hiliares ni mediastínicos mayores de 10 mm. No se identifican lesiones óseas de aspecto agresivo.
Impresión: Vidrio esmerilado y opacidades lineales periféricas bilaterales pueden estar en contexto de una enfermedad intersticial o residual de su neumonía. Ateromatosis aortocoronaria y de vasos supraaórticos.